INFORME DE TC DE TÓRAX
HALLAZGOS: Masa sólida con realce heterogéneo que compromete la región cervical inferior derecha y el mediastino superior, de similar tamaño, aparentemente de origen esofágico, cuyo lumen proximal está colapsado. No se observa cambios en el compromiso de la tráquea superior por parte de la masa respecto a estudio previo. Además comprime el cayado de la vena ácigos, la porción proximal de la vena subclavia derecha y la vena yugular interna derecha, esta última se encuentra trombosada hacia proximal. Bronquios fuentes permeables. Bronquios subsegmentarios de los lóbulos inferiores ocupados por secreciones hipodensas. En los lóbulos inferiores predomina la atelectasia por sobre la condensación. Leve enfisema centrolobulillar y paraseptal de predominio en lóbulos superiores. Múltiples nódulos pulmonares bilaterales, algunos con centro hipodenso, de similar tamaño respecto a estudio previo (imágenes 54, 86, 88, 102, 121, 138, 146, 151, 164, 170, 174, 178, 198, 199, 243, 269). Persisten algunos nódulos de distribución centrolobulillar y opacidades en vidrio esmerilado en el lóbulo medio, segmento superior del lóbulo inferior izquierdo y língula. Derrame pleural leve a izquierda y laminar a derecha. Pericardio sin alteraciones. Corazón de tamaño normal. Adenopatías cervicales, mediastínicas e hiliares bilaterales, sin cambios significativos. Nódulo hipodenso en lóbulo tiroideo izquierdo, sin cambios. Esqueleto torácico sin lesiones traumáticas ni infiltrativas evidentes. Signos de necrosis tubular aguda renal bilateral. Sobredistensión vesicular.
IMPRESIÓN: Masa cervical inferior y mediastínica superior derecha de aspecto neoplásico, sin cambios significativos. En particular, no se observa variaciones significativas del compromiso obstructivo de la vía aérea superior. Resto sin cambios.